Hallazgos: Árbol traqueobronquial principal permeable. Bronquiectasias cilíndricas bilaterales (lóbulos superiores y lóbulo medio), con imágenes de impactación mucosa en bronquios subsegmentarios. Nódulos de 9 mm y de 4 mm en el lóbulo medio (imágenes 69 y 85), y nódulo de 4 mm en el segmento basal lateral del LII (imagen 96), sin cambios. Han aparecido pequeños focos de relleno alveolar en lóbulo medio, segmento apico posterior del LSI y língula, asociados a áreas de atenuación en vidrio esmerilado adyacente. Opacidades nodulares centrolobulillares de predominio en el segmento posterior del LSD. Superficies pleurales y pericardio sin alteraciones. Grandes vasos mediastínicos de calibre y trayecto normales. Corazón de tamaño normal. No se observan linfonodos mediastínicos aumentados de tamaño. Esqueleto toráxico sin lesiones traumáticas ni destructivas.
Impresión: Focos de relleno alveolar y vidrio esmerilado multifocales, compatibles con proceso inflamatorio-infeccioso. Nódulos centrolobulillares en el LSD, por impactación mucosa de vía aérea pequeña. Nódulos sólidos bilaterales, estables. Pequeñas bronquiectasias bilaterales, sin cambios.